Hallazgos:
Tráquea y árbol bronquial principal permeable. Parénquima. Sin focos de condensación o nódulos sospechosos. Pequeñas imágenes nodulares sin variaciones. Banda atelectásica basal izquierda. Pleura normal. Aorta torácica de trayecto y calibre normal. Placas de ateroma en la pared aórtica. Arteria pulmonar de calibre normal. Corazón normal. Linfonodos mediastínicos e hiliares de tamaño normal. Esófago sin alteraciones. Estructura ósea: Cambios degenerativos de columna. Pared torácica: Sin hallazgos.

Impresión:
Sin evidencia de diseminación torácica.